Descripción de hallazgos:
Árbol traqueo-bronquial principal permeable. No han aparecido nódulos pulmonares ni se identifican focos de condensación. No se identifica derrame pleural ni neumotórax. Corazón de tamaño normal. No se identifica derrame pericárdico. Grandes vasos mediastínicos de trayecto y calibre normales. Mínima ateromatosis parcialmente calcificada en origen de la arteria subclavia izquierda y en el arco aórtico. No se observan adenopatías. Esqueleto torácico sin lesiones traumáticas ni destructivas.

Impresión diagnóstica:
Examen sin evidencia de diseminación torácica. Ateromatosis aórtica y subclavia izquierda.